Informe de TC de tórax
Hallazgos: Tráquea y bronquios principales permeables, no se observa secreciones endoluminales. Foco de condensación periférico en el LSI, con imágenes de broncograma aéreo en su interior. No se identifica nódulos sospechosos. Opacidades subpleurales en ambos lóbulos inferiores, probablemente secundario a hipoventilación. Derrame pleural bilateral leve a moderado, de mayor cuantía a derecha. Grandes vasos mediastínicos de calibre y trayecto normal. Arteria pulmonar de calibre conservado. Ateromatosis mixta de la aorta intratorácica. Corazón aumentado de tamaño a expensas de aurícula izquierda dilatada, mide 50 mm en su diámetro AP. Discreto aumento de grosor del intersticio axial. Adenopatías mediastínicas paratraqueales, aorta pulmonares y prevasculares . pequeñas adenopatías hiliares. Esófago con sonda enteral en su interior con extremo distal en duodeno. Columna torácica con signos de espondilosis multisegmentaria. Enfisema partes blandas en la línea de cuello y región submandibular derecha.
Impresión: Condensación del lóbulo superior izquierdo que sugiere proceso inflamatorio - infeccioso. Derrame pleural bilateral leve, mayor a izquierda y discreto aumento grosor del intersticio axial, posiblemente por edema Ateromatosis aórtica.